TOMOGRAFÍA COMPUTADA DE TÓRAX

DESCRIPCIÓN DE HALLAZGOS:
Adecuado contraste de la arteria pulmonar y sus ramas. El examen muestra dilatación y defectos de llenado central compatibles con trombos en ramas para el segmento anterior del lóbulo superior derecho. Todas las ramas segmentarias del lóbulo inferior izquierdo son muy pequeña desde su origen, en dicho lóbulo recibe aporte de muy pequeñas colaterales sistémicas y el flujo de retorno por la vena pulmonar inferior izquierda impresiona enlentecido. Otro pequeño defecto de llenado adosado a la pared de la rama de la arteria pulmonar para el segmento basal lateral del lóbulo inferior derecho, también de aspecto crónico. Pequeñas bandas atelectásicas bibasales y en la periferia del lóbulo superior izquierdo. Tronco de la arteria pulmonar dilatado, mide 32 mm de diámetro, ya estaba presente en examen previo. Cámaras cardíacas de tamaño conservado, con relación ventrículo derecho/ventrículo izquierdo menor a uno. No se observa linfonodos mediastínicos aumentados de tamaño. Superficies pleurales y pericardio sin alteraciones. Tráquea y bronquios principales permeables. Leve engrosamiento parietal bronquial difuso. Enfisema paraseptal leve. No se observa focos de condensación ni nódulos pulmonares de carácter sospechoso. Esqueleto torácico sin lesiones.

IMPRESIÓN:
Hallazgos compatibles con tromboembolismo pulmonar de aspecto agudo para el lóbulo superior derecho. Tromboembolismo pulmonar crónico bilateral con mayor compromiso del lóbulo inferior izquierdo. Dilatación del tronco de la arteria pulmonar. Enfisema pulmonar.